INFORME DE TC DE TÓRAX

ANTECEDENTES CLÍNICOS:
Neoplasia pulmonar etapa IV. Obs tromboembolismo pulmonar.

DESCRIPCIÓN DE HALLAZGOS:
En el territorio vascular pulmonar no se observan defectos de llene que sugieran trombos. En el pulmón derecho se identifica una extensa lesión de aspecto neoplásico, principalmente ocupando el lóbulo inferior con extensión a la región hiliar, que disminuye el de calibre de los vasos para el lóbulo superior e inferior y oblitera algunos ramas segmentarias del lóbulo medio y lóbulo inferior. Arteria pulmonar de calibre conservado, mide 29 mm. Corazón de tamaño normal. No se observan trombos intracavitarios. Aorta de trayecto y calibre conservado. Adenopatías mediastínicas paratraqueales. Disminución de calibre y bronquios del lóbulo superior y obliteración del bronquio del lóbulo inferior y el lóbulo medio. Engrosamiento de septos interlobulillares en el lóbulo medio, de contorno liso y bien definido con algunos nódulos pequeños asociados. Numerosos nódulos pulmonares bilaterales de hasta 4 mm. Leve derrame pleural derecho. Lesiones óseas escleróticas cuerpos vertebrales y esternón, de aspecto secundario.

IMPRESIÓN:
Examen sin evidencia de tromboembolismo pulmonar. Extensa lesión neoplásica pulmonar derecha con signos de invasión bronquial y vascular. Leve derrame pleural derecho. Engrosamiento intersticial en el lóbulo medio compatible con linfangitis carcinomatosa. Metástasis pulmonares Lesiones óseas escleróticas de aspecto metastásico.